Informe de TC de tórax

Hallazgos:
Árbol tráqueo-bronquial principal permeable. Grandes vasos mediastínicos de trayecto y calibre normal. Pulmones bien insuflados, sin focos de condensación ni nódulos. No se observa derrame pleural ni neumotorax No se observa linfonodos mediastínicos aumentados de tamaño. Corazón de tamaño normal. Rasgo de fractura en el 5 y 6 arco costal derecho, no desplazado

Impresión:
Rasgo de fractura en el 5 y 6 arco costal derecho, no desplazado